INFORME DE TC DE TÓRAX

HALLAZGOS:
Tubo endotraqueal en posición alta, con extremo distal a 78 mm de la carina Obstrucción de la raíz bronquios lobares inferiores con contenido hipodenso. Atelectasia y condensación de los lóbulos inferiores. No se observa nódulos pulmonares de aspecto sospechoso. Superficie pleural y pericardio sin alteraciones. Corazón de tamaño normal. Grandes vasos mediastínicos de trayecto y calibre normal. El tronco de la arteria pulmonar mide 32 mm. No observo linfonodos mediastínicos mayores a 10 mm. No observo lesiones óseas de aspecto traumático ni destructivo. Costillas cervicales bilaterales. Cambios post quirúrgicos de gastrectomía en manga. Implantes mamarios bilaterales. Colelitiasis. En el flanco izquierdo llama la atención la presencia de un asa de yeyuno de pared engrosada, con contenido similar densidad a la pared del asa, que pudiera corresponder a una invaginación entero-enteral, parcialmente visible en este estudio.

IMPRESIÓN:
Atelectasia y condensación de los lóbulos inferiores, con obstrucción bronquial por secreciones, compatible con neumonía por aspiración. Tubo traqueal en posición alta. Colelitiasis.